Descripción de hallazgos: Traquea y bronquios permeables, de calibre conservado. Parénquima pulmonar de estructura normal, sin focos de condensación ni nódulos. No se observa derrame pleural. Grandes vasos de trayecto y calibre conservado. Corazón de tamaño normal. Leve cantidad de líquido pericárdico. Linfonodos hiliares y mediastínicos normales.
Impresión: Examen sin hallazgos sugerentes de diseminación secundaria en el tórax.